Informe de TC de tórax
Hallazgos: Se obtiene contraste adecuado de la arteria pulmonar y sus ramas hasta nivel segmentario. No se identifica defecto de llene sugerente de trombos. Abundantes calcificaciones parietales en la aorta torácica. Cámaras cardíacas de tamaño dentro de rangos normales. Extenso derrame pleural bilateral con atelectasia pasiva en ambos lóbulos inferiores. Signos de edema del intersticio axial peribroncovascular y periferico, lo que sugiere algún grado de congestión pulmonar. No se observa neumotórax. Tubo endotraqueal con su extremo con su extremo distal a 5,5 cm de la carina. Sonda transesofágica avanzada hasta abdomen.